INFORME DE TC DE TÓRAX
HALLAZGOS: Árbol traqueo bronquial principal permeable. No observo focos de condensación. Pequeños nódulos calcificados y nódulo paracisural poligonal en el borde posterior de segmento lateral del lóbulo medio, sin cambios significativos. Moderado enfisema centrolobulillar y para septal de predominio apical, sin cambios significativos. No observo derrame pleural. Corazón de tamaño normal. No observo derrame pericárdico. Grandes vasos mediastínicos de trayecto y calibre conservado. Placas calcificadas aórticas. No observo linfonodos mediastínicos aumentados de tamaño. Esqueleto torácico sin lesiones traumáticas ni destructivas, evidentes. Pequeñas lesiones focales hepáticas, hipodensas con aspecto quístico, sin cambios significativos.
IMPRESIÓN DIAGNÓSTICA: Moderado enfisema pulmonar, estable. Nódulos pulmonares estables. Ateromatosis aórtica.